Tomografía computada de tórax
Antecedentes clínicos: Sospecha de tromboembolismo pulmonar.
Hallazgos: Adecuado contraste de la arteria pulmonar y sus ramas, no se observaron defectos de llenado sugerentes de trombos. Tronco arterial pulmonar de calibre normal. Corazón de tamaño conservado, con aparente hipertrofia del VI. Aorta de calibre conservado, con placas de ateroma calcificadas y no calcificadas parietales, así como en los troncos supraaórticos; destaca la presencia un trombo hipodenso de 10 mm de longitud que protruye al lumen parcialmente oclusivo en el tronco arterial braquiocefálico derecho distal, que se insinúa al nacimiento de la arteria subclavia derecha, otra imagen similar de 28 mm de longitud que ocluye más del 50% de diámetro del lumen en la aorta descendente supradiafragmática. Finas imágenes lineales hipodensas luminales en la aorta infradiafragmática. No se observa adenopatías mediastínicas ni derrame pleural. Vía aérea principal permeable. No se observa condensaciones. Discreta dilatación bronquial cilíndrica pulmonar bibasal. Bandas parenquimatosas periféricas paralelas a la pleura bilaterales basales y tenue vidrio esmerilado difuso en los lóbulos inferiores, lóbulo medio y língula. Sin lesiones óseas de carácter agresivo. Leve dilatación de asas de intestino delgado en hemiabdomen superior hasta 25 mm.
Impresión: Sin evidencias de tromboembolismo pulmonar. Trombosis parcial del tronco arterial braquiocefálico derecho y de la aorta descendente. Vidrio esmerilado pulmonar bibasal, que puede ser de origen inflamatorio, patrón inespecífico para Covid 19. Ateromatosis aórtica de troncos supraaórticos. Leve dilatación de asas de intestino delgado.